TC de tórax
Hallazgos: Artefacto de movimiento que limita parcialmente el estudio. Vía áerea principal permeable. Engrosamiento difuso de las paredes bronquiales. Extenso vidrio esmerilado difuso, de mayor densidad central y regiones declives. Engrosamiento septal liso de predominio bibasal y apical. Leve enfisema paraseptal de discreta mayor cuantía. En estas condiciones no se observa nódulos sospechosos evidentes. Atelectasias subsegmentarias bibasales. Leve derrame pleural leve derecho y laminar izquierdo. Cardiomegalia global de predominio izquierdo. Calcificaciones coronarias. Pericardio fino. Grandes vasos de trayecto y calibre normal. Placas calcificadas parietales aórticas y supraaórticas. Adenopatía paratraqueal inferior derecha de hasta 14 mm, sin cambios. No se observa lesiones óseas de aspecto agresivo. Fracturas costales antiguas inferiores derechas levemente desplazadas, sin cambios.
Impresión: Cardiomegalia de predominio izquierdo con signos de edema pulmonar asociados a leve derrame pleural bilateral. Enfisema pulmonar leve, de discreta mayor cuantía. Resto sin cambios significativos que consignar.